TC de tórax

Descripción de hallazgos:
Árbol traqueo-bronquial principal permeable. No se observan imágenes de condensación. Pequeños nódulo de 2 mm y 3mm en segmentos basal lateral y posterior del lóbulo inferior derecho (imágenes de 210 y 255 respectivamente), sin cambios desde 2017. Ya no se observa el nódulo lobulado del segmento basal lateral del lóbulo inferior derecho. No han aparecido nuevos nódulos mayores de 3mm. Superficies pleurales y pericardio sin alteraciones. Corazón de tamaño normal. Extensas calcificaciones en coronarias y algunas en velos de la válvula aórtica. Vasos mediastínicos de calibre conservado. Placas ateromatosas del arco y aorta descendente, en bifurcación del tronco braquiocefálico y origen de la subclavia izquierda. No se observan adenopatías mediastínicas, hiliares ni axilares. Esqueleto torácico sin lesiones agresivas. Espondilosis dorsal.

Impresión:
Se ha resuelto el mayor de los nódulos pulmonares. El resto de los nódulos sólidos muestra estabilidad desde 2017, lo que sugiere benignidad. Ateromatosis aortocoronaria y de vasos supra aórticos.